Hallazgos: Tráquea y bronquios principales permeables, de calibre normal. Atelectasias subsegmentarias en lóbulo medio y língula. Nódulo sólido de 3 mm en segmento posterior del lóbulo superior derecho. No se observa derrame pleural. Grandes vasos de trayecto normal. Aorta ascendente dilatada, de 44 mm de diámetro. Aorta descendente de 26 mm de diámetro. Tronco de la arteria pulmonar de diámetro normal, de 29 mm. Corazón de tamaño normal. Pericardio sin alteraciones. Linfonodos mediastínicos hiliares y parietales normales.
Impresión diagnóstica: Nódulo pulmonar sólido de naturaleza indeterminada. Dilatación de la aorta ascendente.